Hallazgos:
Traquea y bronquios principales permeables. Numerosos nódulos pulmonares de aspecto sólido, cavitados o con centro hipodenso, comprometiendo todos los lóbulos, el mayor de ellos en el segmento anterior del LSI, que mide 13 mm. Bandas cicatriciales en ambos apices. Superficies pleurales lisas, sin derrame. Grandes vasos mediastinicos de trayectoy calibre conservado. Corazon de tamaño normal. Pericardio sin alteraciones. No se observan linfonodos mediastinicos mayores de 10mm.

Impresión diagnóstica:
Multiples nodulos pulmonares bialterales, compatibles con implantes secundarios.